Informe de TC de tórax

Hallazgos:
Árbol tráqueo-bronquial principal permeable. Grandes vasos mediastínicos de trayecto y calibre normal. Pulmones bien insuflados, sin sombras de condensación ni nódulos. No se observa derrame pleural. No se observa linfonodos mediastínicos aumentados de tamaño. Corazón de tamaño normal. Se observa compromiso erosivo en las articulaciones costovertebrales, costotransversas y esternoclaviculares, lo que puede guardar relación con una pelviespondilopatía.